TC de tórax
Hallazgos: Árbol tráqueo-bronquial principal permeable. Grandes vasos mediastínicos de trayecto y calibre normal. Pulmones bien insuflados, sin sombras de condensación. Nódulos pulmonares en el segmento apical del lóbulo superior derecho y en língula, sin variaciones respecto a examen previo. No han aparecido nuevos nódulos. No se observa derrame pleural. No se observa linfonodos mediastínicos aumentados de tamaño. Corazón de tamaño normal.
Impresión: Nódulos pulmonares de naturaleza indeterminada, sin variaciones respecto a TC previa.